TC de tórax

Hallazgos:
Árbol tráqueo-bronquial principal permeable. Bronquio traqueal derecho como variante anatómica. Grandes vasos mediastínicos de trayecto y calibre normal. Pulmones bien insuflados, sin sombras de condensación. Han disminuido de tamaño y densidad los nódulos en vidrio esmerilado ubicados en segmento lateral del LM, midiendo 3 y 8 mm y el apical del LSD, mide 4 mm. No han aparecido nuevos nódulos. Persiste patrón micronodular centrolobulillar sin variación. No se observa derrame pleural. No se observa linfonodos mediastínicos aumentados de tamaño. Corazón de tamaño normal. Catéter vía venosa subclavia derecha con extremo distal en vena cava superior.

Impresión:
Control de aspegilosis pulmonar con disminución del tamaño y densidad de nódulos descritos en examen previo.